Informe de TC de tórax

Hallazgos:
El árbol traqueo bronquial principal se observa permeable. Insuflación pulmonar adecuada. No se identifican nódulos pulmonares. Las estructuras vasculares mediastínicas no presentan alteraciones. No se observa linfonodos mediastínicos aumentados de tamaño. Cámaras cardíacas de tamaño normal.

Impresión diagnóstica:
Examen sin evidencias de diseminación intratorácica de su enfermedad.